Tomografía computada de tórax

Hallazgos:
Estenosis marcada del tercio distal de la tráquea con diámetro transverso de 8 mm en su porción más estrecha, con pérdida de su morfología redondeada y bordes irregulares, determinada por compresión extrínseca de un conglomerado adenopático paratraqueal-subaórtico-subcarinal con extensión a compartimento cervical bajo lateralizado a derecha, de centro hipodenso con aspecto necrotizante, que se comunica a través de al menos 5 pequeños tractos fistulosos a la tráquea distal y al bronquio fuente derecho, mide aproximadamente 80 x 65 x 104 mm en los ejes transverso, anteroposterior y céfalo caudal respectivamente. Secreciones traqueales bajas que se extienden a ambos bronquios fuentes, sin ocluirlos. Se observa otras adenopatías subcarinales de hasta 18 mm y una hiliar derecha de 20 mm. Engrosamiento bronquial difuso con tapones mucosos en bronquios segmentarios y subsegmentarios mayor en lóbulos inferiores. Extensos nódulos centrolobulillares, en vidrio esmerilado y otros subsólidos, que determinan imágenes en “árbol en brote” que se distribuyen en todos los lóbulos pulmonares derechos, mayor en LM, y en menor medida en língula y LSI. Se asocian a condensaciones cavitadas, la de mayor tamaño en segmento medial del LM de 24 x 19 x 15 mm y otra adyacente de 14 x 14 mm. También a nódulos cavitados en segmento lateral del LM de 13 mm (imagen 208) y 7 mm (imagen 164), 11 mm en segmento medial del LID (imagen 208) y 8 mm en segmento apical del LSD (imagen 97). Leve enfisema paraseptal y centroacinar. Superficies pleurales y pericardio sin alteraciones. Corazón de tamaño normal. Dilatación de la porción ascendente de la aorta hasta 40 mm. Tronco de la arteria pulmonar mide 29 mm. Placas de ateroma cálcicas en pared de aorta descendente. No se observan lesiones óseas de aspecto agresivo en el esqueleto torácico.

Impresión:
Hallazgos pulmonares concordantes con infección por micobacterias con diseminación endobronquial. Considerar tuberculosis post primaria como diagnóstico más probable. Conglomerado adenopático mediastínico necrotizante que estenosa la tráquea distal, comunicándose a ésta y al bronquio fuente derecho a través de tractos fistulosos. Leve enfisema pulmonar. Dilatación de la aorta ascendente. Ateromatosis aórtica.